HALLAZGOS: Árbol traqueo-bronquial principal permeable. No se observa imágenes de condensación ni nódulos pulmonares mayores de 5 mm. Superficies pleurales y pericardio sin alteraciones. Corazón de tamaño normal. Grandes vasos mediastínicos de trayecto y calibre normales. Calcificaciones en el arco aórtico y aorta descendente. No se observan linfonodos mediastínicos aumentados de tamaño. Esqueleto torácico sin lesiones traumáticas ni infiltrativas evidentes. Reservorio de quimioterapia en región pectoral derecha con extremo en vena cava superior. Signos de esófago entero anastomosis. No se observa masas adyacentes.
IMPRESIÓN: Examen sin evidencias de diseminación torácica. Ateromatosis aórtica.